Informe de TC de tórax

Descripción de hallazgos:
Árbol traqueo-bronquial principal permeable. Parénquima pulmonar sin imágenes de condensación. Nódulos pulmonares sólidos bilaterales bien definidos, con realce heterogéneo, cuatro de ellos de mayor tamaño que en examen previo: · Segmento anterior LSD: 7 mm (medía 2.5 mm). · Segmento medial LM: 7 mm (medía 2 mm) · Segmento basal posterior del LID: 4 mm (medía 2 mm) · Segmento basal posterior LII peribroncovascular: 16 mm (medía 12 mm). Los restantes nódulos pulmonares no han variado de tamaño. Banda parenquimatosa lingular inferior, de aspecto residual. No se observan linfonodos mediastínicos aumentados de tamaño. Corazón de tamaño normal. Pericardio sin alteraciones. Grandes vasos mediastínicos de calibre y trayecto normales. No se observa derrame pleural. Esqueleto torácico sin lesiones destructivas. Nódulo hipodenso tiroideo derecho de 5 mm.

Impresión:
Nódulos pulmonares bilaterales, algunos de mayor tamaño que en examen previo.